TC DE TÓRAX
HALLAZGOS: Tráquea y bronquios permeables. Pulmones adecuadamente insuflados. No se observan imágenes de condensación ni nódulos mayores de 3 mm Aorta torácica y arteria pulmonar de calibre conservado. Corazón de tamaño normal. No se observan adenopatías hiliares o mediastínicas. Linfonodos cervicales inferiores y axilares normales. Estructura ósea sin lesiones destructivas o infiltrativas.
IMPRESIÓN: Examen sin hallazgos patológicos.